TC DE TÓRAX
HALLAZGOS: Árbol traqueo-bronquial principal permeable. Pulmones sin imágenes de condensación. Nódulos de 19 mm en el segmento superior del LID (imagen 121) y de 11 mm en el segmento apicoposterior del LII (imagen 85). Atelectasias parciales bibasales. Leve derrame pleural bilateral. Corazón de tamaño normal. Pericardio sin alteraciones. Grandes vasos mediastínicos de trayecto y calibre normales. Placas ateromatosas calcificadas aórticas. Linfonodo cervical inferior izquierda aumentado de tamaño hasta 15 mm. Algunos linfonodos periesofágicos derechos de hasta 9 mm. Esqueleto torácico sin lesiones infiltrativas. Tornillos interpedunculares en cuerpos vertebrales L1 y L2. Catéter subclavio izquierdo con extremo distal en vena cava superior. Sonda enteral con extremo distal en esófago inferior.
IMPRESIÓN: Nódulos pulmonares bilaterales compatibles con implantes secundarios. Leve derrame pleural bilateral. Adenopatía cervical inferior izquierda. Ateromatosis aórtica.